DESCRIPCIÓN DE HALLAZGOS:
Árbol traqueo-bronquial principal permeable. Aumento de grosor de las paredes bronquiales. Atelectasia y focos de relleno alveolar y áreas de vidrio esmerilado en lóbulo inferior izquierdo. Imagen nodular hiperdensa alargada de 11 mm, posiblemente broncocele. Nódulo de 4 mm en el segmento apicoposterior de lóbulo superior izquierdo (imagen 62). Bandas atelectásicas basales derechas. Superficies pleurales y pericardio sin alteraciones. Corazón de tamaño normal. Ateromatosis calcificada aórtica. Grandes vasos mediastínicos de trayecto y calibre normales. No se observan linfonodos mediastínicos aumentados de tamaño. Esqueleto torácico sin lesiones traumáticas ni infiltrativas evidentes. Tiroides aumentada de tamaño.

IMPRESIÓN:
Hallazgos pulmonares compatibles con proceso inflamatorio-infeccioso en lóbulo inferior izquierdo. Pequeño nódulo de lóbulo superior izquierdo de naturaleza indeterminada. Ateromatosis calcificada aortica. Bocio.